Tomografía computada de tórax
Descripción de hallazgos: Árbol traqueo bronquial principal permeable. No se visualizan nódulos pulmonares mayores de 4 mm ni focos de condensación. Escasas imágenes de enfisema centrolobulillar de predominio de lóbulos superiores. Bandas atelectásicas subsegmentarias en la língula, LM y LII. No se observa derrame pleural. Superficies pleurales y pericardio sin alteraciones. Corazón de tamaño aumentado, a expensas de la aurícula izquierda. Grandes vasos mediastínicos de trayecto y calibre normales. Placas de ateroma con calcificaciones en aorta y troncos supraaórticos. No se observan linfonodos mediastínicos aumentados de tamaño. Hernia hiatal por deslizamiento. Esqueleto torácico sin lesiones infiltrativas. Espondilosis dorsal. Pequeña calcificación mamaria derecha.
Impresión: Examen sin evidencias de diseminación neoplásica en tórax. Mínimo enfisema pulmonar. Ateromatosis aórtica y de troncos supraaórticos. Hernia hiatal.